TC de tórax
Hallazgos: Árbol tráqueo-bronquial principal permeable. Disminución de volumen del lobulo superior derecho a expensas de atelectasia cicatricial del segmento anterior, asociada a bronquiectasias. Bulas periféricas en lóbulo superior derecho Nódulo calcificado de 3mm subcisural derecho. Nódulos de 3mm y otro de 5 mm en segmento superior del lobulo inferior derecho. Nódulo de 3mm en segmento apical derecho. Grandes vasos mediastínicos de trayecto y calibre normal. No se observa derrame pleural. No se observa linfonodos mediastínicos aumentados de tamaño. Corazón de tamaño normal. No se observan lesiones en esqueleto toráxico.
Impresión diagnóstica: Pequeños nodulos pulmonares de aspecto indeterminado. Atelectasia cicatricial segmentaria del lobulo superior derecho.